TOMOGRAFÍA COMPUTADA DE TÓRAX
DESCRIPCIÓN DE HALLAZGOS: Examen técnicamente adecuado, con buena opacificación de la arteria pulmonar y sus ramas. No se observan defectos de llene en el árbol arterial pulmonar compatibles con trombos. Tronco de la arteria pulmonar dilatado, mide 34 mm de diámetro. Cardiomegalia, con relación VD/VI < 1. Marcapasos en región pectoral izquierda, con dos electrodos continuos, con extremos distales en atrio y ventrículo derechos. Aorta torácica permeable, sin evidencias de diseccion. El resto de los grandes vasos mediastínicos, sin alteraciones. No se observan linfonodos mediastínicos aumentados de tamaño. Leve engrosamiento de intersticio adyacente a ramas segmentarias de arteria pulmonar, inespecifico. Superficies pleurales y pericardio sin alteraciones. Árbol traqueo-bronquial principal permeable. Pulmones adecuadamente insuflados, sin imágenes de condensación ni nódulos sospechosos. Esqueleto torácico sin lesiones traumáticas ni infiltrativas evidentes. Clips quirúrgicos en el lecho vesicular.
IMPRESIÓN DIAGNÓSTICA: Examen sin evidencias de tromboembolismo pulmonar. Signos de hipertensión pulmonar caracterizado por dilatación del tronco de la arteria pulmonar. Cardiomegalia.